TC de tórax
Hallazgos: Árbol traqueo-bronquial principal permeable. Pulmones sin imágenes de condensación ni nódulos. Leve enfisema pulmonar paraseptal. Superficies pleurales y pericardio sin alteraciones. Corazón de tamaño normal. Ateromatosis aórtica y coronaria. Grandes vasos mediastínicos de trayecto y calibre normales. Algunas várices periesofágicas. No se observan linfonodos mediastínicos aumentados de tamaño. Linfonodo diafragmático anterior derecho de 7 mm y axilar izquierdo de 12 mm. Fractura por acuñamiento de T12, con leve pérdida de alineamiento del muro posterior vertebral. Ginecomastia bilateral.
Impresión diagnóstica: Fractura de T12. Pequeñas adenopatías diafragmática anterior derecha y axilar izquierda. Enfisema pulmonar leve.